Tomografía computada de tórax

Hallazgos:
Árbol traqueobronquial principal permeable. Pequeño traqueocele posterolateral derecho. No se observa focos de condensación. En el segmento anterior del lóbulo superior derecho se identifica 2 pequeños nódulos subpleurales, el mayor de ellos de 5 mm (imagen 122). En el lóbulo medio hay un nódulo de 3 mm (imagen 193). En segmento lingular del lóbulo superior izquierdo se observan 2 nódulos, el mayor de ellos subpleural de 6 mm (imagen 186). Tenues opacidades reticulares periféricas de predominio basal, mayor a izquierda. Superficie pleural sin alteraciones. Corazón de tamaño normal. No se observa derrame pericárdico. Grandes vasos mediastínicos de calibre y trayecto normales.Calcificaciones parietales de las arterias coronarias. No se observa linfonodos mediastínicos aumentados de tamaño. Esqueleto torácico sin lesiones traumáticas ni infiltrativas evidentes.

Impresión:
Pequeños nódulos pulmonares bilaterales, de naturaleza indeterminada. Signos de enfermedad pulmonar intersticial leve. Ateromatosis cálcica de arterias coronarias.